TC de tórax
Hallazgos: Árbol tráqueo-bronquial principal permeable. Grandes vasos mediastínicos de trayecto y calibre normales. El tronco de la arteria pulmonar mide 23mm. Pulmones bien insuflados, sin imágenes de condensación. El nódulo del segmento anterior del LSI que antes medía 6mm, actualmente mide 14mm y muestra continuidad con otros nódulos de hasta 7mm de disposición broncovascular en este segmento. Nódulo del segmento lingular inferior que antes media 3 mm, actualmente mide 7mm Adyacente al nódulo de 8 mm, descrito en segmento basal anteromedial del LII han aparecido otros nódulos de hasta 15 mm. Ya no son evidentes los nódulos descritos en el segmento apicoposterior del LSI. y segmento superior del LII. Adenopatías hiliares izquierdas confluentes de hasta 37mm medido en el eje axial No se observa derrame pleural. No se observa linfonodos mediastínicos aumentados de tamaño. Corazón de tamaño normal.
Impresión: Progresión de nódulos pulmonares izquierdos y aparición de conglomerado de adenopatías hiliares izquierdas.